TOMOGRAFÍA COMPUTADA DE TÓRAX
DESCRIPCIÓN DE HALLAZGOS: Examen técnicamente adecuado, con buena opacificación de la arteria pulmonar y sus ramas. No se observan defectos de llene en la arteria pulmonar y sus ramas compatibles con trombos. Grandes vasos mediastínicos de calibre normal. En particular, el tronco de la arteria pulmonar mide 22 mm. Ateromatosis aórtica y de vasos supraaórticos. Corazón de tamaño normal, con relación VD/VI < 1. No se identifica derrame pericárdico. Ateromatosis coronaria. No se aprecian linfonodos aumentados de tamaño. Linfonodos mediastínicos e hiliares derechos calcificados, sin cambios. Discreto aumento del derrame pleural bilateral, actualmente de leve cuantía y mayor a izquierda. Vía aérea principal permeable. Persiste de similares características el compromiso pulmonar, con similar extensión y densidad de los focos de condensación y vidrio esmerilado bilaterales de predominio en los lóbulos inferiores, y signos sugerentes de organización. Se mantienen las bandas cicatriciales con bronquiectasias en los lóbulos superiores, sin variaciones. No se identifican lesiones óseas traumáticas ni de características agresivas. Lesión quística renal derecha de 40 mm, sin cambios.
IMPRESIÓN: Examen sin evidencia de tromboembolismo pulmonar. Estabilidad en la extensión y densidad del compromiso pulmonar bilateral, con signos de organización. Leve derrame pleural bilateral, mayor a izquierda. Resto del estudio sin cambios significativos.